Tomografía computada de tórax

Hallazgos:
Se logra adecuado contraste a nivel de arteria pulmonar y ramas segmentarias. No se observan defectos de llene sugerentes de trombos. Arteria pulmonar a nivel de la bifurcación de calibre normal. Cámaras cardiacas de tamaño normal, sin desviación de septo y con relación VD/VI menor a 1. Grandes vasos mediastínicos de trayecto y calibre normal. Traquea y bronquios principales permeables. Leve enfisema paraseptal en lóbulos superiores. Pequeños nódulos bilaterales (al menos 4), el mayor de ellos de 6 mm en segmento lateral de lóbulo medio. Nódulo de 4 mm en segmento basal lateral de LID. Nodulo subpleural de 3 mm en segmento basal anterior de LID. No se observan imágenes de condensación ni derrame pleural. No se observa linfonodos mediastínicos aumentados de tamaño.

Impresión:
Examen negativo para tromboembolismo pulmonar. Pequeños nódulos pulmonares de naturaleza indeterminada. Enfisema pulmonar.